Informe de TC de tórax

Descripción de hallazgos:
Arbol traqueo-bronquial principal permeable. Pulmones adecuadamente insuflados, sin imágenes de condensación. Múltiples nódulos pulmonares y sub-pleurales bilaterales con realce periférico, de mayor tamaño y número que en estudio previo. A modo de ejemplo, la lesión de mayor tamaño del segmento apicoposterior izquierdo mide 33 mm (previamente 26 mm). La masa sólida hipovascular del tercio inferior del hemitórax derecho, adyacente a la cúpula frénica y pericardio, también ha aumentado de tamaño, mide 90 x 60 mm (previamente 44 x 31 mm), sin extensión aparente a estructuras circundantes. No se observa derrame pleural ni pericárdico. Corazón de tamaño normal. Grandes vasos mediastínicos de trayecto y calibre normales. Catéter venoso en vena cava superior. No se observan linfonodos mediastínicos aumentados de tamaño. Fractura del tercer arco costal anterior derecho asociado a masa de partes blandas, ésta última de mayor tamaño. Lesión lítica en el cuerpo vertebral de L1 compatible con un implante secundario, mide 14 mm (previamente 8 mm). Lesión lítica esternal, de la escápula derecha y octava costilla izquierda..

Impresión:
Aumento de tamaño de los nódulos pulmonares bilaterales. Aumento significativo de tamaño de la masa del hemitórax basal derecho. Fractura del tercer arco costal anterior asociado a masa de partes blandas adyacente, esta última de mayor tamaño que en estudio anterior. Lesiones óseas líticas de mayor tamaño.